Informe de TC de tórax
Hallazgos: Árbol tráqueo-bronquial principal permeable. Grandes vasos mediastínicos de trayecto y calibre normal. En comparación con estudio anterior se observa una disminución de opacidades en vidrio esmerilado persistiendo en menor cuantía como imágenes condensantes peribroncovasculares y subpleurales de predominio medio y basal. No se observa derrame pleural. No se observa linfonodos mediastínicos aumentados de tamaño. Corazón de tamaño normal.
Impresión: Control neumopatía bilateral que demuestra evolución del compromiso en vidrio esmerilado hacia condensaciones periféricas y peribroncovasculares.